Antecedentes:
Obs neoplasia vesicular. Etapificación.

Hallazgos:
Vía aérea permeable. Parénquima sin focos de condensación o nódulos sospechosos. No se observa derrame pleural. Aorta de trayecto y calibre conservado. Algunas placas de calcio en la pared aórtica y el territorio coronario izquierdo Aumento de calibre de la arteria pulmonar, mide 34 mm. Corazón de tamaño normal. Adenopatía periesofágica de 13 mm. Adenopatía de la cadena mamaria derecha de 16 mm. Adenopatías cervicales inferiores izquierdas de hasta 17 mm de diámetro mayor. Estructura ósea sin lesiones destructivas o infiltrativas.

Impresión diagnóstica:
Adenopatía periesofágica, de la cadena mamaria derecha y cervicales inferiores izquierdas. Aumento de calibre de la arteria pulmonar.